Tomografía computada de tórax

Descripción de hallazgos:
Vía aérea principal permeable. No se observan imágenes de condensación. Nódulos pulmonares bilaterales menores de 4 mm. No se observa derrame pleural ni neumotórax. Grandes vasos mediastínicos de trayecto y calibre conservados. Corazón de tamaño normal. No se observan linfonodos mediastínicos mayores de 10 mm. Nódulo sólido de 22 x 22 mm subdiafragmático anterior izquierdo, en íntimo contacto con la pared inferior del diafragma Imagen hipodensa de 21 mm en el segmento VI hepático, que puede corresponder a quiste. Nódulo hipodenso de 11 mm renal derecho, de aspecto quístico.

Impresión:
Pequeños nódulos pulmonares bilaterales de naturaleza indeterminada. Nódulo sólido subdiafragmático anterior izquierdo de naturaleza indeterminada.